Informe de TC de tórax

Hallazgos:
Tráquea y bronquios permeables, de calibre conservado. Parénquima pulmonar derecho de estructura normal, sin foco de condensación. Moderado derrame pleural izquierdo homogéneo de baja densidad (6 UH). Atelectasia pasiva en el lóbulo inferior izquierdo y língula. En la superficie pleural izquierda persisten las placas parcialmente calcificadas, sin cambios significativos al comparar con el estudio anterior. También se observa un engrosamiento en la superficie pleural a derecha, también sin variaciones. Grandes vasos de trayecto y calibre conservado. No se observan defectos de llene del territorio vascular pulmonar que sugieran tromboembolismo. Corazón de tamaño normal. Pericardio sin alteraciones. Linfonodos hiliares y mediastínicos de tamaño normal. No se identifican lesiones óseas.

Impresión:
Derrame pleural izquierdo moderado. Placas pleurales izquierdas parcialmente calcificadas, sin cambios. Atelectasia pasiva del lóbulo inferior izquierdo y parte del lóbulo superior.